Hallazgos:
Árbol tráqueo-bronquial principal permeable. Grandes vasos mediastínicos de calibre normal. Tronco venoso izquierdo aberrante de curso retroaortico. Pulmones bien insuflados, sin imágenes de condensación ni nódulos. No se observa derrame pleural ni neumotórax. No se observa linfonodos mediastínicos aumentados de tamaño. Corazón de tamaño normal. En cortes cervicales se ve ausencia de lóbulo izquierdo de la tiroides.

Impresión:
Examen sin evidencia de extensión torácica de enfermedad neoplásica.